Tomografía computada de tórax
Descripción de hallazgos: Vía aérea principal permeable. Focos de vidrio esmerilado peribroncovascular en el lóbulo inferior derecho, especialmente en el segmento superior. No se observa focos de condensación delimitados ni nódulos sospechosos. Derrame pleural izquierdo leve y laminar derecho. Aumento de calibre de la arteria pulmonar hasta 31 mm. Restantes vasos mediastínicos de calibre conservado. Corazón de tamaño normal. Calcificaciones coronarias. No se observa derrame pericárdico. Linfonodos mediastínicos de tamaño normal. Pequeñas hernias diafragmáticas anterior y posteriores con contenido adiposo. Aumento difuso de la densidad ósea, posiblemente secundario a nefropatía crónica. No se observa lesiones óseas destructivas. Nódulo con calcificación gruesa en mama derecha de 11 mm.
Impresión: Focos de vidrio esmerilado en el lóbulo inferior derecho de aspecto inflamatorio. Derrame pleural bilateral leve. Ateromatosis coronaria. Aumento de calibre del tronco de la arteria pulmonar.